TC de tórax
Descripción de hallazgos: Árbol tráqueo-bronquial principal permeable. Grandes vasos mediastínicos de trayecto y calibre normal. Pulmones bien insuflados, sin sombras de condensación. Pequeño nódulo en segmento superior del lóbulo inferior derecho, de naturaleza indeterminada, mide 5 mm. Finas bandas lineales atelectásicas, laminares, pequeñas, bibasales. No hay signos sugerentes de contusión pulmonar. No se observa derrame pleural ni neumotorax. No se observa linfonodos mediastínicos aumentados de tamaño. Corazón de tamaño normal. En ventana ósea se identifica rasgo de fractura transverso en base de apófisis tranversa derecha de vértebra L1, sin desplazamiento.
Impresión diagnóstica: Pequeño nódulo en segmento superior del lóbulo inferior derecho, de naturaleza indeterminada. Finas bandas lineales atelectásicas, laminares, pequeñas, bibasales.